Hallazgos: Vía aérea principal permeable. Secreciones traqueales. No se observa focos de condensación ni nódulos pulmonares de carácter sospechoso, tampoco derrame pleural. Grandes vasos mediastínicos permeables y de calibre normal. Corazón de tamaño normal, no se observa derrame pericárdico. Linfonodos mediastínicos normales. Esqueleto sin lesiones de carácter destructivo. En los cortes visibles del abdomen no se observa nuevos hallazgos respecto de tomografía del día previo.
Impresión: Sin hallazgos patológicos.